TC de tórax

Hallazgos:
Se observan pequeñas opacidades nodulares superiores, posiblemente inflamatorias. Los pequeños nódulos calcificados descritos en los exámenes previos se mantienen estables. Árbol traqueo-bronquial principal permeable. No se identifican focos de condensación. Leve atenuación en vidrio esmerilado y patrón reticular de predominio basal y periférico, con algunas bronquiolectasias por tracción, asociado a engrosamiento septal liso. No se observa panalización. Escasas imágenes de enfisema. Superficies pleurales y pericardio sin alteraciones. Corazón de tamaño normal. Grandes vasos mediastínicos de calibre normales. Arteria subclavia derecha aberrante, con variante anatómica. Placas de ateromas calcificadas en el arco aórtico. No se observan linfonodos mediastínicos aumentados de tamaño. Esqueleto torácico sin lesiones infiltrativas.

Impresión:
Pequeños nódulos calcificados de aspecto benigno, sin cambios con respecto a estudios previos. Hallazgos sugerentes de enfermedad pulmonar intersticial inicial, sin cambios significativos. Ateromatosis aortica.